Informe de TC de tórax

Descripción de hallazgos:
Árbol traqueo-bronquial principal permeable. No se observan imágenes de condensación. Pequeñas opacidades pleuroparenquimatosas hacia el aspecto posterior de ambos ápices pulmonares, de aspecto residual. No se identifica nódulos pulmonares sospechosos. Nódulos pulmonares derechos calcificados benignos, los de mayor tamaño de 10 y 3 mm en lóbulo inferior izquierdo y que se correlacionan con los descritos en radiografía de tórax previa. Grandes vasos mediastínicos de calibre conservado. Placas ateromatosas calcificadas aórticas. También se identifican placas cálcicas en vasos supraaórticos, con una placa de mayor grosor y concéntrica en el tronco braquiocefálico izquierdo que impresiona disminuir el lumen vascular. Pericardio sin alteraciones. Pequeño defecto de fusión del aspecto posterior de ambos hemidiafragmas, con ascenso de escaso contenido adiposo (hernias de Bochdalek). No se observa derrame pleural. Corazón de tamaño normal. Calcificaciones en el plano valvular aórtico y en vasos coronarios. No se identifican linfonodos mediastínicos aumentados de tamaño. Esqueleto torácico sin lesiones infiltrativas evidentes. Cambios degenerativos multisegmentarios en columna. Calcificación de 4 mm en la glándula tiroides.

Impresión:
Nódulos pulmonares calcificados benignos. Ateromatosis aortocoronaria y de vasos supraaórticos Hernias de Bochdalek